TOMOGRAFÍA COMPUTADA DE TÓRAX
HALLAZGOS: Cambios postquirúrgicos de reemplazo de aorta ascendente. En control actual se observa el flap de disección ya conocido, de similar magnitud y extensión que en estudio previo. Se inicia desde el arco aórtico hacia distal con extensión infradiafragmática y se insinúa en el origen de las arterias subclavia izquierda y del tronco braquiocefálico. Arteria carótida común izquierda, subclavia izquierda y tronco braquiocefálico con flujo a partir del lumen verdadero. Los segmentos distales visibles de los vasos supraaórticos no muestran alteraciones. Aorta ascendente mide 32 mm. Diámetro máximo de aorta torácica a nivel del arco distal, donde mide 40 mm. Corazón de tamaño normal. Arterias coronarias permeables en sus segmentos proximales. Ya no se identifica derrame pericárdico, observando leve engrosamiento del pericardio de hasta 3 mm. Tronco de la arteria pulmonar de 31 mm, sin cambios. Árbol traqueobronquial principal permeable. No se observan imágenes de condensación ni nódulos pulmonares mayores de 5 mm. Escasas opacidades subpleurales basales izquierdas, posiblemente por decúbito o bien de origen residual. Ya no se observa se observa derrame pleural. Linfonodos mediastínicos de tamaño conservado. Esqueleto torácico sin evidencia de lesión traumática o infiltrativa. Clips quirúrgicos en mediastino y suturas metálicas de esternotomía en línea media.
IMPRESIÓN: Disección aórtica Stanford A operada, sin cambios significativos con respecto a estudio previo. Leve engrosamiento pericárdico. Dilatación del tronco de la arteria pulmonar, sin cambios.